Informe de TC de tórax

Hallazgos:
Examen técnicamente adecuado, con buena opacificación de la arteria pulmonar y sus ramas. No se identifican defectos de llene del árbol de la arteria pulmonar, sugerentes de trombos. Moderado a severo derrame pleural, mayor a derecha, asociado a atelectasias pasivas. Derrame pericardico moderado. Tronco de la arteria pulmonar de 30 mm de diámetro. Cámaras cardiacas con relación VD/VI < 1. Cardiomegalia global. Calcificación en el plano valvular aórtico. Dilatación de aorta ascendente, la que mide hasta 41 mm. No se observan linfonodos mediastínicos aumentados de tamaño. Árbol traqueo-bronquial principal permeable. Opacidades bibasales en vidrio esmerilado, podrían ser hipoventilatorias. Esqueleto torácico sin lesiones traumáticas ni infiltrativas evidentes.

Impresión diagnóstica:
Examen sin evidencias de tromboembolismo pulmonar. Moderado a severo derrame pleural bilateral, mayor a derecha y atelectasias pasivas secundarias. Moderado derrame pericardico. Cardiomegalia. Arteria pulmonar de calibre en límite normal alto.Dilatación de aorta ascendente.Calcificación en plano valvular aórtico.